Informe de TC de tórax
Antecedentes: Dolor torácico estudio.
Hallazgos: Examen técnicamente adecuado, con buena opacificación de la arteria pulmonar en sus mamas. No se observan defectos de llenado en el árbol arterial pulmonar compatible con trombos. El tronco de la arteria pulmonar mide 29 mm de diámetro. Cámaras cardíacas de tamaño conservado, con relación VD/VI menor a 1. Grandes vasos mediastínicos de calibre conservado. Ateromatosis aórtica difusa. No se observan linfonodos mediastínicos aumentados de tamaño. Superficies pleurales normales. Vía aérea principal permeable. No se observa imágenes de condensación pulmonar ni nódulos pulmonares mayores 5 mm de diámetro. Enfisema paraseptal bilateral en ambos lóbulos superiores y trazas de centrolobulillar. Atelectasias lineales subsegmentarias en base pulmonar izquierda. Espondilosis dorsal. No se visualizan lesiones óseas traumáticas ni destructivas en el esqueleto torácico.
Impresión: No se observan imágenes sugerentes de tromboembolismo pulmonar. Leve enfisema paraseptal en lóbulos superiores y trazas de centrolobulillar. Ateromatosis aórtica.